TC de tórax
Hallazgos: Se logra adecuado contraste a nivel de arteria pulmonar y sus ramas segmentarias.No se identifica defectos de llene endoluminales compatibles con trombos. Arteria pulmonar de calibre normal, mide hasta 23 mm de diámetro máximo. La relación ventrículo derecho - ventrículo izquierdo es menor a 1 y no se observa desviación del tabique interventricular hacia la izquierda. Aorta toráxica, troncos arteriales supra aórticos y arteria pulmonar de calibre normal. Placas ateromatosas en vasos supra aórticos, aorta torácica y arterias coronarias. Corazón de tamaño normal, sin derrame pericardico. Electrodos de marcapasos bicameral, con extremo distal en aurícula y ventrículo derechos. Árbol tráqueo-bronquial principal de calibre normal y permeable. Finas bandas atelectásicas basales subsegmentarias a derecha. Pulmones bien insuflados, sin condensación. Nódulo de 7mm en el segmento posterior basal del LID. No hay derrame pleural ni neumotórax. No se observa linfonodos aumentados de tamaño. Fracturas del cuarto al séptimo arcos costales derecho, con cambios reparativos, sin evidencias de consolidación avanzada. Fractura por aplastamiento de T7. Cálculo calcificado en vesícula biliar.
Impresión diagnóstica: Examen negativo para tromboembolismo pulmonar actual. Nódulo pulmonar derecho de naturaleza indeterminada. Ateromatosis de vasos supra aórticos, aorta torácica y arterias coronarias. Colelitiasis.